Hallazgos: Observación isquemia mesentérica. Se dispone tomografía computada de agosto del 2018 para comparar. Hallazgos. Tráquea y bronquios de calibre normal, permeables. Atelectasias subsegmentarias bibasales. Leve ascenso del hemidiafragma derecho de la actualidad. No se han agregado áreas de condensación. Nódulos 5 y 2 mm en el lóbulo medio, estables. No se ha agregado derrame pleural. Corazón aumentado de tamaño, por dilatación de cavidades derechas. Dilatación de las venas cavas. Ateromatosis coronaria. Cambios postquirúrgicos de revascularización miocárdica. Arteria pulmonar de 29 mm, de calibre normal. Aorta de calibre normal, elongada, con placas de ateroma parcialmente calcificadas de alto riesgo, de bordes irregulares, que no han variado respecto a control previo. Persisten placas ulceradas en aorta descendente de 5 mm, sin variación. No se han agregado flap de disección ni hematomas. Elongación y ateromatosis de tronco vasculares supraaórticos, sin cambios. No se han agregado adenopatías. Pequeña hernia hiatal, sin variación. No se han agregado lesiones óseas. Cerclajes esternales sin alteraciones.
Impresión: Dilatación de cavidades cardiacas derechas. Importante ateromatosis aórtica y de troncos supraaórticos, con placas de ateroma ulceradas en aorta descendente, sin cambios. Resto de examen sin variación respecto del control previo del 5 de agosto de 2018.